Informe de TC de tórax
Antecedentes clínicos: Linfoma de Hodgkin. Enfermedad pulmonar difusa. Exposición laboral.
Hallazgos: Tráquea y bronquios permeables, de calibre conservado. Signos de enfermedad pulmonar intersticial caracterizado por retículo subpleural bilateral, asociado a aumento atenuación en vidrio esmerilado en esta misma zonas y algunas bronquiectasias por tracción, particularmente en el lado derecho. Estas alteraciones predominan en la regiones medias. No se observa panalización focos de condensación o micronódulos. Se observan algunas zonas de vidrio esmerilado en áreas alejadas del retículo, especialmente en las bases. No hay signos sugerentes de atrapamiento aéreo en los cortes en espiración. Superficies pleurales normales, sin derrame. Aorta torácica de trayecto y calibre conservado. Placas de calcio en la pared aórtica y arterias coronarias. Corazón de tamaño normal. Leve cantidad de líquido pericárdico. Persisten las adenopatías mediastínicas e hiliares descritas en estudio previo. Adenopatías retrocrurales. Estructura ósea sin lesiones destructivas o infiltrativas.
Impresión: Enfermedad pulmonar intersticial con patrón radiológico indeterminado, sin características típicas de neumonía intersticial usual o NSIP. Adenopatías hiliares y mediastínicas concordantes con el diagnóstico de linfoma.